Informe de TC de tórax

Hallazgos:
Vía aérea central permeable. Traqueocele posterolateral derecho de 10 mm. Cambios postquirúrgicos de lobectomía inferior derecha, sin masas circundantes. No se identifican focos de condensación ni nódulos pulmonares. Atelectasias subsegmentarias bibasales. No se observa derrame pleural ni neumotórax. Corazón de tamaño normal, sin derrame pericárdico. Grandes vasos mediastínicos de trayecto y calibre normales. No se identifican adenopatías mediastínicas ni axilares Esqueleto óseo torácico sin lesiones óseas de aspecto agresivo. Nódulos tiroideos hipodensos bilaterales, de hasta 11 mm a derecha.

Impresión:
Nódulos tiroideos bilaterales.